TC de tórax

Descripción de hallazgos:
Árbol traqueo-bronquial principal permeable. Algunas bronquiectasias cilíndricas bilaterales. Focos de atenuación en vidrio esmerilado, parcheados peribroncovasculares, especialmente en los lóbulos superiores. Patrón de atenuación en mosaico pulmonar bilateral, con atrapamiento aéreo. Algunos nódulos pulmonares bilaterales, la mayoría menor de 5 mm y con morfología de linfonodo intrapulmonar. No se observa nódulos sospechosos. No se observa derrame pleural, tampoco neumotórax. Corazón de tamaño normal. Pericardio sin alteraciones. El tronco arteria pulmonar está dilatado, mide 33 mm. Placas ateromatosas parcialmente calcificadas en aorta y coronarias. Dilatación del segmento proximal de los troncos supraaórticos, el tronco braquiocefálico impronta y determina leve disminución de calibre anterior de la tráquea. No se observa linfonodos mediastínicos aumentados de tamaño. Esqueleto torácico sin evidencia de lesiones traumáticas ni destructivas, con cambios degenerativos multisegmentarios. Nódulos calcificados esplénicos.

Impresión diagnóstica:
Bronquiectasias bilaterales y signos de bronquiolitis constrictiva. Focos parcheados de vidrio esmerilado bilaterales, inespecíficos. Dilatación de la arteria pulmonar. Ateromatosis aortocoronaria.